TC DE TÓRAX
HALLAZGOS: nuevamente se observan múltiples nódulos pulmonares, el mayor localizado en el segmento apical del lóbulo superior derecho, sólido con pequeño broncograma aéreo, que mide 8 mm, sin cambios significativos. El resto de los nódulos subsolidos ubicados en el lóbulo superior derecho y pericisurales izquierdosno ahn variado y no han aparecido nuevos nódulos. No se observan adenopatías mediastínicas de tamaño aumentado. Corazón de tamaño normal. Grandes vasos mediastínicos de trayecto y calibre normales. Ateromatosis cálcica aórtica y de arterias coronarias. Superficies pleurales y pericardicas de aspecto conservado. Esqueleto torácico sin alteraciones.
IMPRESIÓN DIAGNÓSTICA: Control de nódulos pulmonares sin cambios significativos respecto examen previo. Ateromatosis aortocoronaria. /addendum 12-Nov-14 Addendum creado por [NOMBRE] Addendum: Donde dice: “se cuenta con examen previo del 03.12.2014 para comparar” , debe decir: “se cuenta con examen previo del 03.12.2013 para comparar. Donde dice: “… y pericisurales izquierdosno ahn variado y no han aparecido nuevos nódulos.” Debe decir: …. y pericisurales izquierdos no han variado y no han aparecido nuevos nódulos.